TC de tórax

Descripción de hallazgos:
Árbol traqueo-bronquial principal permeable. Leve engrosamiento bronquial difuso. No se observa imágenes de condensación Tenues densidades nodulares centrolobulillares periféricas en los lóbulos superiores, pudieran corresponder a bronquiolitis respiratoria en relación con hábito tabáquico. Pequeño nódulo subpleural del segmento basal posterior del lóbulo inferior izquierdo, de 5 mm, sin cambios. Superficies pleurales y pericardio sin alteraciones. Corazón de tamaño normal. Grandes vasos mediastínicos de trayecto calibre normales. Calcificaciones parietales aórticas. No se observa linfonodos mediastínicos aumentados de tamaño. Esqueleto torácico sin lesiones traumáticas ni infiltrativas. Leve incurvación escoliótica de columna dorsal en S itálica.

Impresión diagnóstica:
Pequeño nódulo pulmonar del lóbulo inferior izquierdo, sin cambios significativos. Ateromatosis aórtica.